Informe de TC de tórax
Hallazgos: Árbol traqueo-bronquial principal permeable. No se identifica imágenes de condensación. Varios nódulos pulmonares periféricos en los lóbulos superiores, de hasta 4 mm. No se observa nódulos sospechosos. Engrosamiento septal liso pulmonar bilateral y leve del intersticio axial. Leve derrame pleural bilateral. No se observa derrame pericárdico. Imagen hipodensa central con dilatación en la rama de la arteria pulmonar para el segmento basal posterior del lóbulo inferior derecho, con extensión ramas subsegmentarias. Otra imagen similar en rama subsegmentaria posterior del lóbulo inferior izquierdo, en este estudio no angiográfico. Tronco de la arteria pulmonar de calibre normal, mide 28 mm de diámetro. Crecimiento de la aurícula izquierda, relación VD/VI < 1. Grandes vasos mediastínicos de calibre y trayecto normales. No se observan linfonodos mediastínicos aumentados de tamaño. Esqueleto torácico sin lesiones traumáticas ni infiltrativas evidentes. Glándula tiroides aumentada de tamaño a expensas de un nódulo de 18 mm en el lóbulo derecho. Aneurisma de la arteria esplénica de hasta 13 mm de diámetro, parcialmente calcificado.
Impresión diagnóstica: Tromboembolismo pulmonar de aspecto agudo segmentario derecho y subsegmentario izquierdo, sin signos de sobrecarga ventricular derecha. Algunos signos de edema pulmonar. Leve derrame pleural bilateral. Nódulo tiroideo derecho. Dilatación de aurícula izquierda. Pequeños nódulos pulmonares bilaterales de naturaleza indeterminada.